Tomografía computada de tórax
Hallazgos: Tráquea y bronquios principales permeables. No se observan focos de condensación pulmonar. Engrosamiento peribronquial de un bronquio subsegmentario posterior del lóbulo superior derecho. Además se un patrón micronodular micronódulos con compromiso de ambas cisuras pleurales. Aumento de tamaño de los nódulos pulmonares bilaterales, a modo ejemplo el nódulo pulmonar del segmento superior del lóbulo inferior derecho (imagen 143), mide 7 mm (previamente 3mm) y el del segmento basal posterior del lóbulo inferior izquierdo (185), mide 8 mm (previamente 3 mm). No se observa derrame pleural. Corazón de tamaño normal. Pericardio fino. Grandes vasos mediastínicos de trayecto y calibre normales. Adenopatías perihiliares bilaterales y paratraqueal baja derecha, de hasta 11 mm. Esqueleto torácico sin lesiones de aspecto agresivo. Nódulo tiroideo derecho hipodenso de 6 mm de diámetro, sin cambios.
Impresión: Aumento de tamaño de nódulos pulmonares bilaterales. Patrón micronodular de distribución perilinfática. Su asociación con adenopatías mediastínicas e hiliares sugieren reacción sarcoidea.